Informe de TC de tórax
Hallazgos: Vía aérea principal permeable. No se observa imágenes de condensación. Pequeños nódulos pulmonares subpleurales bilaterales de hasta 4 mm. No se observa derrame pleural ni neumotórax. Grandes vasos mediastínicos de trayecto y calibre normales. Corazón de tamaño normal. Linfonodos mediastínicos de tamaño normal.
Impresión diagnóstica: Pequeños nódulos pulmonares bilaterales de naturaleza indeterminada.